Descripción de hallazgos:
Control empiema drenado, neumonía izquierda. Se compara con examen del 3 de mayo de 1019. Hallazgos. Vía aérea principal permeable. Leve derrame pleural izquierdo, de leve menor cuantía, presenta aisladas burbujas de gas, de menor cuantía que en examen previo. Se han retirado los tubos pleurales izquierdos. Campo pulmonar derecho sin alteraciones significativas. Leve enfisema de partes blandas en pared torácica izquierda, en relación a trayecto de tubo. Corazón y vasos del mediastino sin cambios. Linfonodos mediastínicos levemente aumentados de tamaño hasta 11 mm. Resto sin variaciones significativas.